Hallazgos:
Árbol tráqueo bronquial principal permeable. No se observa foco de condensación ni nódulos de carácter sospechoso. Superficies pleurales y pericardio sin alteraciones. Corazón de tamaño normal. Calcificaciones coronarias. Las venas pulmonares izquierdas confluyen en un solo vaso morfología sacular de aproximadamente 24 mm en el plano axial, que drena en la aurícula izquierda. Restantes vasos mediastínicos de trayecto y calibre normales. No se observa linfonodos mediastínicos mayores de 10 mm de diámetro menor. Esqueleto torácico sin lesiones líticas ni infiltrativas evidentes.

Impresión:
Sin evidencias de compromiso secundario. Aneurisma de venas pulmonares izquierdas. Ateromatosis coronaria.